Tomografía computada de tórax

Hallazgos:
Vía aérea principal permeable. No se observa focos de condensación. No se observa nódulos pulmonares sospechosos. Atelectasias bibasales, mayores a derecha. Leve derrame pleural derecho y laminar izquierdo. Grandes vasos mediastínicos permeables y de calibre normal. Corazón de tamaño normal. Mínima cantidad de líquido pericárdico. Linfonodos mediastínicos de tamaño normal. No se observa adenopatías axilares. Aumento de la densidad de las partes blandas de la región axilar izquierda, con algunas burbujas de gas, posiblemente en relación con instalación de catéter. Lesión osteolítica del cuerpo vertebral T6 asociado componente de partes blandas que se extiende a la región paravertebral derecha y del tejido adiposo extrapleural derecho.

Impresión diagnóstica:
Lesión osteolítica con componente de partes blandas de T5 de aspecto neoplásico. Leve derrame pleural derecho y laminar izquierdo. Atelectasias bibasales.